Informe de TC de tórax

Hallazgos:
Tráquea y vía aérea central permeable de calibre normal. No hay masas o nódulos pulmonares sospechosos. Superficies pleurales libres, sin derrame. Corazón y vasos del mediastino de calibre y trayecto normal. No hay adenopatías. No hay derrame pleural ni pericárdico. La estructura ósea no muestra evidencias de lesiones destructivas. Hay un reservorio en pared torácica superior izquierda con extremo distal de catéter en vena cava superior, los cuales se ven permeables.

Impresión diagnóstica:
Sin evidencias de diseminación torácica.